Descripción de hallazgos: Vía aérea principal permeable. No se observa focos de condensación ni nódulos pulmonares de morfología sospechosa. Engrosamiento septal liso pulmonar bilateral asociado a tenue vidrio esmerilado. Patrón de atenuación en mosaico pulmonar bilateral. Leve derrame pleural derecho y laminar izquierdo. Dilatación de la arteria pulmonar, descrita previamente, mide 38 mm. Las ramas proximales también están dilatadas y sufren amputación brusca hacia distal. Corazón aumentado de tamaño, a expensas de las aurículas, especialmente a izquierda. Aneurisma del septo interauricular de 11 mm de profundidad. Calcificación del anillo mitral. No se observa derrame pericárdico. Calcificaciones coronarias. Dilatación de la aorta ascendente, mide 51 mm. Calcificaciones parietales en la aorta y los vasos supraaórticos. No se observaron adenopatías. Sin lesiones óseas de carácter agresivo. Acuñamiento cuerpo vertebral T12.
Impresión: Leve derrame pleural derecho y laminar izquierdo. Signos de congestión pulmonar. Hallazgos tomográficos compatibles con hipertensión pulmonar. Cardiomegalia. Aneurisma de la aorta ascendente. Ateromatosis aortocoronaria. Acuñamiento vertebral dorsal inferior.